TOMOGRAFÍA COMPUTADA DE TÓRAX
HALLAZGOS: Árbol tráqueo bronquial principal permeable. Bronquio porcino como variante. Moderado enfisema centrolobulillar y paraseptal, con pequeñas bulas en ambos ápices, sin cambios. No se identifican imágenes de condensación ni nódulos pulmonares. Bandas de aspecto cicatricial basal izquierdo. Pequeñas placas calcificadas pleurales bilaterales, de hasta 4 mm de espesor y 7 mm de longitud. No se identifica derrame pleural. Corazón de tamaño normal, con calcificaciones en arterias coronarias derecha e izquierda. No se observan adenopatías hiliares o mediastínicas. Ateromatosis calcificada aórtica, en arteria pulmonar izquierda y en el origen de la arteria subclavia derecha. No se observan lesiones óseas traumáticas ni destructivas en el esqueleto torácico.
IMPRESIÓN: Moderado enfisema pulmonar sin cambios. Bandas cicatriciales en la base izquierda, sin cambios. Ateromatosis aórtica y coronaria.